Informe de TC de tórax
Hallazgos: Árbol tráqueo-bronquial principal permeable. Pulmones bien insuflados, sin imágenes de condensación ni nódulos. Linfonodos intrapulmonares de aspecto benigno. No se observa derrame pleural. Calcificación pleural basal posterior izquierda aislada. Aorta ascendente presenta discreta dilatación a nivel de la raíz donde mide hasta 45 x 38 mm asociada a ateromatosis cálcica y coronaria. Arteria pulmonar de calibre conservado. No se observa linfonodos mediastínicos aumentados de tamaño. Corazón de tamaño normal. Elementos metálicos de cirugía de revascularización miocárdica desde arteria mamaria interna. Electrodos epicárdicos in situ. Discreta dilatación esofágica media y distal, sin observar aumento de la densidad del mediastino posterior. Elementos metálicos de cerclaje esternal continuos.
Impresión: Examen sin hallazgos patológicos.